TC de tórax

Descripción de hallazgos:
Árbol tráqueo-bronquial principal permeable. Grandes vasos mediastínicos de trayecto y calibre normal. Pulmones bien insuflados, sin imágenes de condensación. Enfisema centrolobulillar y paraseptal de predominio en lóbulos superiores. Aumento de grosor de las paredes bronquiales, con impactación mucosa de bronquios subsegmentarios. Bronquiectasias cilíndricas en el lóbulo medio y língula con imágenes en árbol en brote sugerentes de impactación mucosa de vía aérea pequeña. Nódulo de 3mm en el segmento lateral basal del lóbulo inferior izquierdo (LII). Nódulo de 3mm en el segmento posterior basal del LII. Nódulo calcificado de 3mm en el segmento superior del lóbulo inferior derecho. Nódulo de 2mm en el segmento apical del lóbulo superior derecho (LSD). Nódulo de 2mm calcificado en el segmento lateral basal del lóbulo inferior derecho. Nódulo de 3mm en el segmento posterior del LSD. No se observa derrame pleural ni neumotórax. No se observa linfonodos mediastínicos aumentados de tamaño. Corazón de tamaño normal.

Impresión diagnóstica:
Enfisema centrolobulillar y paraseptal. Signos de enfermedad de la vía aerea. Nódulos pulmonares de naturaleza indeterminada. Nódulos calcificados de aspecto benigno.